TC de tórax
Hallazgos: Arbol bronquial principal permeable. Parénquima pulmonar sin evidencias de enfermedad pulmonar difusa. Escasos elementos de fibrosis cortical en el lóbulo inferior derecho secundaria a compresión de gruesos osteofitos de cuerpos vertebrales dorsales. Superficies pleurales sin alteraciones. Corazón de tamaño normal. Se observa mínimo derrame pericárdico. Grandes vasos mediastínicos de calibre y trayecto normal. Escasas placas calcificadas en el arco aórtico. No se observan linfonodos mediastínicos aumentados de tamaño. Espondilosis dorsal. Leve a moderada dilatación de la vía biliar extrahepática, mide 13 mm, sin un factor obstructivo evidente por este método. Linfonodo en la curvatura menor gástrica de 8 mm.
Impresión diagnóstica: Sin evidencia de enfermedad pulmonar difusa.